TC de tórax

Descripción de hallazgos:
Examen técnicamente adecuado, con buena opacificación de la arteria pulmonar y sus ramas. No se observan defectos de llene en el árbol arterial pulmonar compatibles con trombos. Tronco de la arteria pulmonar de 25 mm de diámetro. Cámaras cardiacas de tamaño conservado, con relación VD/VI < 1. Aorta elongada con múltiples placas ateromatosas calcificadas. Resto de grandes vasos mediastínicos sin alteraciones. No se observan linfonodos mediastínicos aumentados de tamaño. Superficies pleurales y pericardio sin alteraciones. Árbol traqueo-bronquial principal permeable. Pulmones adecuadamente insuflados, sin imágenes de condensación ni nódulos sospechosos. Leve retículo y bronquiectasias por tracción en áreas dependientes, que podría ser secundario a fenómenos de hipoventilación. Leve enfisema paraseptal. Cambios degenerativos de cuerpos vertebrales torácicos y fractura en cuña de vértebra T11.

Impresión diagnóstica:
Examen sin evidencia de tromboembolismo pulmonar. Leve enfisema paraseptal Ateromatosis aórtica. Fractura en cuña de cuerpo vertebral T11.